Tomografía computada de tórax

Descripción de hallazgos:
Aorta torácica de calibre y trayecto conservados en todos sus segmentos. Leve ateromatosis aórtica sin signos de complicación. Troncos supraaórticos permeables y de calibre conservado, con leve ateromatosis proximal en el tronco arterial y el origen de la subclavia izquierda. Medidas de la aorta: • Anillo valvular: 26 mm • Región sinusal: 35 mm • Unión sino-tubular: 33 mm • Aorta ascendente: 36 mm Tronco de la arteria pulmonar de 29 mm de diámetro. Corazón de tamaño normal. No se observan linfonodos mediastínicos ni hiliares aumentadas de tamaño. Superficies pleurales sin alteraciones. No se identifica derrame pleural. Árbol traqueo-bronquial principal permeable. Leve engrosamiento bronquial difuso. Fina cicatriz parenquimatosa en el lóbulo superior derecho. No se observan imágenes de condensación ni nódulos sospechosos. Fino retículo y vidrio esmerilado posterior bilateral, probablemente por hipoventilación. Leve enfisema paraseptal y tras enfisema centrilobulillar. Atelectasias subsegmentarias en el segmento posterior del lóbulo superior derecho, língula y en ambas bases. Pequeña hernia hiatal. Esqueleto torácico sin lesiones de aspecto agresivo. Acuñamiento anterior del cuerpo vertebral T7. Esclerosis y fragmentación de la cabeza humeral derecha, de probable origen secuelar traumático. Fractura antigua parcialmente consolidada de la lámina vertebral derecha de T5. Quistes renales izquierdos de aspecto simple, de hasta 15 mm.

Impresión:
Leve enfisema pulmonar. Atelectasias subsegmentarias bilaterales. Acuñamiento anterior del cuerpo vertebral T7 y fracturas antiguas de la lámina izquierda de T5 y de la cabeza humeral derecha. Quistes simples renales izquierdos.